Hallazgos:
Vía aérea principal permeable. No observo imágenes de condensación ni nódulos pulmonares sospechosos. Nódulos calcificados bibasales, benignos. No observo derrame pleural. Corazón de tamaño normal. Pericardio sin alteraciones. Grandes vasos mediastínicos de trayecto y calibre conservado. El tronco de la arteria pulmonar mide 25 mm. Leve dilatación de arterias bronquiales desde la aorta descendente proximal, hasta 3 mm. No se observa linfonodos mediastínicos aumentados de tamaño. Esqueleto torácico sin lesiones de carácter agresivo.

Impresión:
Examen sin evidencia de diseminación de primario conocido.